Informe de TC de tórax

Hallazgos:
Vía aérea principal permeable. Cambios post lobectomía inferior izquierda, con diminución de volumen del campo pulmonar ipsilateral y clips quirúrgicos en hilio, sin variaciones. Estabilidad de los nódulos sólidos en el segmento ápico-posterior de 6 mm (imagen 128) y paracisural derecho de 4 mm (imagen 137). Nódulos en vidrio esmerilado de 6 mm en el segmento ápico-posterior (imagen 98) y basal lateral del LID (imagen 226), sin cambios. Nódulo calcificado de 4 mm en el segmento apical del LSD, de aspecto benigno. No se identifican otros nódulos sospechosos ni imágenes de condensación. Bandas parenquimatosas en língula, de aspecto cicatricial, sin cambios. Superficies pleurales y pericardio sin alteraciones. Corazón de tamaño normal. Grandes vasos mediastínicos de trayecto y calibre normales. No se observan linfonodos aumentados de tamaño. Esqueleto torácico sin lesiones traumáticas ni infiltrativas evidentes. Nódulos tiroideos hipodensos de hasta 8 mm, sin cambios significativos.

Impresión:
Control de cáncer pulmonar tratado, con estabilidad de los nódulos pulmonares. Resto del estudio sin cambios significativos.